TC de tórax

Hallazgos:
Se obtuvo buena representación del tronco y las ramas de la arteria pulmonar. No se observan defectos de llenado sugerentes de trombos. Calibre del tronco de la arteria pulmonar alcanza 2,8 cm. La relación entre el diámetro del ventrículo derecho y el ventrículo izquierdo es menor a 1. Aorta toracica de calibre normal, permeable al igual que sus ramas principales. Arterias bronquial izquierda (una) y toracobronquial derecho, permeables, de calibre normal. Tráquea y vía aérea principal permeable. Se observan áreas de atenuación en vidrio esmerilado predominantemente en segmento lingular del lóbulo superior izquierdo, y segmento posterior de lóbulo superior derecho, y menos definidas en lóbulo medio, segmento superior lóbulo inferior derecho y lóbulo inferior izquierdo. No se observan focos de condensación, No se observa derrame pericárdico ni derrame pleural. No se observan adenopatias mediastínicas.

Impresión diagnóstica:
Examen sin evidencia de TEP. Los hallazgos descritos pueden corresponder a focos de hemorragia alveolar.